DESCRIPCIÓN DE HALLAZGOS:
Vía aérea principal permeable. Atelectasia en banda en el segmento medial del lóbulo medio. No se observa focos de condensación ni nódulos pulmonares. Cisura accesoria en el lóbulo inferior derecho. Grandes vasos mediastínicos permeables y de calibre conservado. Reservorio de quimioterapia subcutáneo torácico anterior derecho con extremo distal de catéter en la unión cavo atrial superior. Leve dilatación de arterias bronquiales. Corazón de tamaño normal, leve cantidad líquido pericárdico. No se observan adenopatías hiliares ni mediastínicas. Linfonodo axilar izquierdo de 10 mm, de morfología redondeada, que no ha variado. Sin lesiones óseas de carácter agresivo.

IMPRESIÓN DIAGNÓSTICA:
Sin evidencias de diseminación torácica. Leve dilatación de arterias bronquiales.